TC DE TÓRAX

DESCRIPCIÓN DE HALLAZGOS:
Destaca en este estudio la presencia de un flap de disección que se inicia en el arco aórtico, distal al origen de la arteria subclavia izquierda y se extiende al tercio medio de la aorta descendente, con una longitud aproximada de 130 mm, que comprime al lumen verdadero, reduciéndolo en aproximadamente dos tercios de su diametro. El lumen falso se encuentra parcialmente trombosado en sus extremos proximal y distal, siendo tenuemente denso en fase sin contraste a esos niveles, pero la mayor parte del lumen falso presenta un realce progresivo con el medio de contraste en fase arterial y venosa, con un flujo de entrada de medio de contraste a través de una pequeña solución de continuidad del flap intimal de aproximadamente 4 x 6 mm (ejes transverso y longitudinal) en su aspecto supero lateral derecho (Imagen 92). De este lumen falso se originan al menos 5 ramas intercostales bilaterales. Dilatación aneurismática desde el inicio de la aorta descendente hasta 55 mm de diámetro, hasta la aorta infradiafragmática a la altura del tronco celiaco donde alcanza 35 mm de diámetro. Extensa enfermedad ateromatosa difusa mixta, que determina irregularidad en el lumen de la aorta. Se observa una ulcera penetrante ateromatosa en el tercio inferior de la aorta descendente, de 11 x 26 x 60 mm en sus ejes transverso, anteroposterior y longitudinal respectivamente y otra ulcera penetrante ateromatosa a nivel de la aorta infradiafragmática, que mide 10 x 18 x 36 mm en los mismos ejes. Medidas de la aorta: Segmento Medida (mm) Anillo valvular aórtico 37 mm Aorta ascendente proximal 36 mm Istmo 30 mm Aorta descendente 46 mm Aorta infradiafragmática 37 mm Aorta a la altura del tronco celíaco 35 mm Aorta a la altura de la arteria mesentérica superior 25 mm Aorta a la altura de las arterias renales 25 mm Aorta infrarrenal 23 mm Tronco de la arteria pulmonar de 25 mm de diámetro. Corazón de tamaño normal. Linfonodos mediastínicos de tamaño normal. Superficies pleurales y pericardio sin alteraciones. Árbol traqueo-bronquial principal permeable. Pulmones adecuadamente insuflados, sin imágenes de condensación ni nódulos. Esqueleto torácico sin lesiones traumáticas ni destructivas evidentes. Quiste renal simple de 12 mm en el riñón izquierdo.

IMPRESIÓN:
Disección de la aorta torácica Stanford tipo B, con un flujo de entrada a través de una pequeña solución de continuidad del flap intimal a nivel de la aorta descendente proximal. Ulceras penetrantes de la aorta descendente distal y de la aorta infradiafragmática. Dilatación aneurismática de aorta descendente, según lo descrito. Extensa enfermedad ateromatosa aórtica difusa.